TOMOGRAFÍA COMPUTADA DE TÓRAX

HALLAZGOS:
Tráquea y bronquios fuentes permeables. Ocupación por secreciones e los bronquios para los segmentos basales del lóbulo inferior izquierdo. Atelectasia de segmento apicoposterior de LSI y bronquiectasias bilaterales sin cambios. Densidades nodulares centrolobulillares, algunas con morfología de “árbol en brote”, especialmente en el lóbulo inferior izquierdo y algunos focos de condensación peribronquiales bilaterales, que han aumentado respecto a examen previo. Nódulos pulmonares sin modificaciones. Áreas de atenuación en mosaico bilaterales. Grandes vasos mediastínicos de trayecto y calibre normal. No se observa derrame pleural. Linfonodos mediastínicos, axilares y supraclaviculares aumentados de tamaño hasta 12 mm.

IMPRESIÓN:
Signos de compromiso infeccioso pulmonar, con leve progresión respecto a estudio previo. Bronquiectasias bilaterales sin cambios. Adenopatías axilares, mediastínicas y supraclaviculares.